Hallazgos: Examen técnicamente adecuado, con buena opacificación de la arteria pulmonar y sus ramas. No se observan defectos de llenado en el árbol arterial pulmonar compatibles con trombos. Tronco de la arteria pulmonar de 23 mm de diámetro. Leve dilatación del ventrículo derecho, de 48 mm de diámetro transverso. No se observa derrame pericárdico. Grandes vasos mediastínicos sin alteraciones. Catéter yugular y de inserción periférica izquierdos con extremos distales en vena cava superior. No se observan linfonodos mediastínicos aumentados de tamaño. Superficies pleurales sin alteraciones. Árbol traqueo-bronquial principal permeable con escasas secreciones a nivel de la tráquea. Tubo endotraqueal con extremo distal a 30 mm de la carina. Mayor extensión de las opacidades en vidrio esmerilado parcheadas periféricas y peribroncovasculares en todos los lóbulos. Mayor componente condensante en lóbulos superiores y aparición de signos de organización (disminución de volumen, dilatación y distorsión de estructuras vasculares). Sonda enteral avanzada en estómago. Esqueleto torácico sin lesiones de aspecto agresivo.
Impresión: Examen sin evidencias de tromboembolismo pulmonar. Mayor extensión del compromiso pulmonar respecto a estudio previo.